Informe de TC de tórax

Hallazgos:
Árbol tráqueo-bronquial principal permeables. Grandes vasos mediastínicos de trayecto y diámetro normal. Pulmones bien insuflados, sin imágenes de condensación ni nódulos sospechosos. Pequeños nódulos sólidos en relación al plano cisural mayor, uno a cada lado, el mayor de 5mm., sugieren corresponder a linfonodos intrapulmonares. Pequeños nódulos , el mayor de 2mm, se localizan en ambos lóbulos superiores, especialmente a derecha. No se observa derrame pleural ni neumotórax. No se observa linfonodos mediastínicos aumentados de tamaño. Corazón de tamaño normal.

Impresión:
Examen sin hallazgos significativos actuales.